TC de tórax

Descripción de hallazgos:
Árbol tráqueo-bronquial principal permeable. Imagen densa de 3 mm en el segmento anteromedial del LII, que puede corresponder a impactación mucosa Banda densa basal izquierda, compatible con fenómenos atelectásicos subsegmentarios. Opacidad en vidrio esmerilado en el LII y língula inespecíficos. Pleural y pericardio sin alteraciones. Corazón de tamaño normal. Grandes vasos mediastínicos de trayecto y calibre normal. El tronco de la arteria pulmonar mide 25 mm, la aorta ascendente 32 mm. No se observa linfonodos mediastínicos aumentados de tamaño. No se observan lesiones óseas destructivas

Impresión diagnóstica:
Examen sin evidencias de diseminación de su enfermedad en el tórax